TC DE TÓRAX
HALLAZGOS: Examen técnicamente adecuado, con buena opacificación de la arteria pulmonar y sus ramas. Se observa defecto de llene central en ramas segmentarias de la arteria pulmonar a nivel de la bifurcación para el segmento basal lateral y anterior, compatible con trombo. Tronco de la arteria pulmonar de 26 mm de diámetro. Cámaras cardiacas de tamaño conservado, con relación VD/VI < 1. Grandes vasos mediastínicos sin alteraciones. Ateromatosis aórtica y coronaria. No se observan linfonodos mediastínicos aumentados de tamaño. Superficies pleurales y pericardio sin alteraciones. Árbol traqueo-bronquial principal permeable. Pulmones adecuadamente insuflados, sin imágenes de condensación. Opacidades reticulares subpleurales bilaterales de localización postero-basal. Patrón micronodular bilateral que predominan en las regiones medias y superiores de ambos pulmones, sin cambios. Pequeño foco de condensación basal lateral derecho. Dos nódulos de 3 mm (imagen 181) en segmento medial del lóbulo medio y en segmento superior de língula. Nódulo de 4 mm parcialmente calcificado paracisural izquierdo. Cambios de aspecto cicatricial apicales. Enfisema centrolobulillar aislado. Esqueleto torácico sin lesiones traumáticas ni infiltrativas evidentes. Imagen levemente expansiva costal izquierda, sin cambios al comparar con estudio previo.
IMPRESIÓN DIAGNÓSTICA: Hallazgos compatibles con tromboembolismo pulmonar sin de signos sobrecarga ventricular derecha. Pequeño foco de condensación basal derecho que corresponde a hemorragia o infarto. Patrón micronodular bilateral que plantea el diagnostico de una enfermedad granulomatosa. Aterosclerosis aórtica y coronaria.